TOMOGRAFÍA COMPUTADA DE TÓRAX

HALLAZGOS:
Vía aérea principal permeable. Engrosamiento de las paredes bronquiales. No se observa focos de condensación ni nódulos pulmonares sospechosos. Moderado enfisema pulmonar de predominio paraseptal. Fino retículo periférico en el pulmón derecho, de predominio basal. No se observa panalización. No se identifica derrame pleural. Leve engrosamiento pleural apical bilateral. Grandes vasos del mediastino de calibre conservado. Calcificaciones parietales aórticas y en troncos supraaórticos. Corazón de tamaño conservado. Calcificaciones coronarias. No se observa derrame pericárdico. Linfonodos mediastínicos de tamaño normal. Pequeña hernia hiatal por deslizamiento. Esqueleto torácico sin lesiones destructivas. Nódulo suprarrenal derecho de 32 mm, con densidad promedio de 8 UH, con algunas calcificaciones gruesas.

IMPRESIÓN DIAGNÓSTICA:
Enfisema pulmonar moderado. Signos de enfermedad pulmonar intersticial leve. Ateromatosis aortocoronaria. Nódulo suprarrenal derecho con caracteres de adenoma. Pequeña hernia hiatal.